HALLAZGOS: Árbol tráqueo-bronquial principal permeable. Grandes vasos mediastínicos de trayecto y calibre normal. Pequeños focos de condensación bilaterales periféricos y con distribución peribronquial. No se identifican lesiones cavitadas ni fibrosis. No se observa derrame pleural ni neumotórax. No se observan linfonodos mediastínicos aumentados de tamaño. Corazón de tamaño normal. Calcificaciones de las válvulas aortica y mitral.
IMPRESIÓN: Focos de condensación periféricos y con distribución peribronquial. Probablemente en el contexto de neumonia organizada.